Informe de TC de tórax
Descripción de hallazgos: Tubo de traqueostomía bien situado. Arbol traqueobronquial principal permeable. Hay focos de condensación en el lóbulo inferior derecho , língula y lóbulo inferior izquierdo. No se observa derrame pleural. Grandes vasos mediastínicos de calibre y trayecto normal. Corazón de tamaño normal, relación ventrículo derecho-ventrículo izquierdo menor a 1. Sonda enteral en esófago con extremo distal en estómago. No observo linfonodos mediastínicos mayores a 10 mm.
Impresión: Los focos de condensación descritos son compatibles con neumonia.